TC de tórax
Hallazgos: Árbol tráqueo-bronquial principal permeable. Grandes vasos mediastínicos de trayecto y calibre normal. Pulmones bien insuflados. Múltiples focos nodulares de relleno alveolar, sin mayores modificaciones con respecto a estudio previo, algunos de ellos han confluido y uno a nivel del segmento basal posterior izquierdo se ha cavitado, lo que esta dentro de los cambios esperados en la evolución de una aspergillosis pulmonar Bronquiectasias de ambos lóbulos superiores, asociados a retracción del parénquima compatible con cambios fibróticos secuelares, mayor a izquierda, sin modificaciones. No se observa derrame pleural. Adenopatía subcarinal sin cambios Corazón de tamaño normal.
Impresión: Patrón de relleno alveolar nodular multifocal, sin cambios significativos. Adenopatía mediastínica sin cambios.